TOMOGRAFÍA COMPUTADA DE TÓRAX
HALLAZGOS: Árbol traqueo-bronquial principal permeable. No se observa foco de condensación ni nódulos sospechosos. Superficies pleurales y pericardio sin alteraciones. Corazón de tamaño normal. Grandes vasos mediastínicos de trayecto y calibre conservado. Placas ateromatosas parcialmente calcificadas en aorta, troncos supraaórticos, coronaria izquierda y valvular aórtica. No se observa linfonodos mediastínicos aumentados de tamaño. No se observa lesiones óseas traumáticas ni destructivas evidentes. Esófago - entero anastomosis permeable. Reservorio de quimioterapia en pared torácica derecha con catéter con extremo distal en vena cava superior.
IMPRESIÓN: Examen sin evidencias de diseminación intratorácica. Ateromatosis aortocoronaria.